Hallazgos:
Vía aérea principal permeable. No se observa focos de condensación ni nódulos sospechosos. No se identifica derrame pleural. Grandes vasos mediastínicos permeables y de calibre conservado. Corazón de tamaño normal. No se observa derrame pericárdico. En el mediastino medio, contactando la aurícula izquierda, la pared lateral derecha del esófago y la pared anterolateral derecha de la aorta descendente se observa una lesión nodular de límites bien definidos, que mide aproximadamente 43 x 35 x 37 mm, con pared casi imperceptible, sin nódulos ni tabiques, de baja densidad (promedio 27 UH) que no presenta realce significativo tras la administración de medio contraste y ejerce discreto efecto de masa sobre estructuras antes mencionadas, presentando con de ellas un fino plano de clivaje adiposo. Linfonodos mediastínicos menores de 10 mm. No se observa adenopatías hiliares ni axilares. Linfonodos hiliares derechos calcificados. Esqueleto torácico sin lesiones destructivas.

Impresión:
Masa de aspecto quístico del mediastino medio (visceral), que, por su ubicación, puede corresponder a quiste de duplicación esofágico y menos probablemente de duplicación broncogénico.